Informe de TC de tórax
Hallazgos: Atelectasia cicatricial del lóbulo superior derecho, con bronquiectasias cilíndricas en su espesor y algunas calcificaciones gruesas. Bronquiectasias cilíndricas en el lóbulo superior izquierdo y lóbulo medio, con contenido denso en algunas de ellas. En el segmento apicoposterior del lóbulo superior izquierdo se observa una imagen nodular hipodensa ovalada de aproximadamente 20 mm, que impresiona en relación con la vía aérea. El pulmón izquierdo se observa disminuido de volumen, a expensas del lóbulo inferior, el que presenta atelectasia retráctil de imágenes cilíndricas con contenido hipodenso, que posiblemente correspondan a bronquios ocupados por contenido hipodenso, hallazgo que también está presente en el bronquio lobar. Nódulos y micronódulos centrolobulillares definidos, algunos con configuración de "árbol en brote" en el lóbulo medio y lóbulo superior izquierdo en la región apical. Patrón en mosaico de perfusión pulmonar bilateral, de predominio derecho. Superficies pleurales y pericardio sin alteraciones. Corazón de tamaño normal. Grandes vasos mediastínicos de trayecto y calibre normales. Dilatación de arterias bronquiales desde la aorta descendente hacia el hilio pulmonar izquierdo, fundamentalmente al lóbulo inferior, de hasta 2,2 mm. No se observa linfonodos mediastínicos aumentados de tamaño. Esqueleto torácico sin lesiones traumáticas ni infiltrativas evidentes. Prótesis mamarias bilaterales.
Impresión diagnóstica: Signos de bronquiolitis infecciosa de lóbulo medio y lóbulo superior izquierdo. Enfermedad crónica inflamatoria de la vía aérea central y periférica, con bronquiectasias, impactaciones mucosas y signos de bronquiolitis constrictiva. Atelectasia cicatricial del lóbulo superior derecho y atelectasia crónica del lóbulo inferior izquierdo.